HALLAZGOS: Vía aérea central permeable. No se observa focos de condensación. Tampoco hay evidencia de nódulos sospechosos. Nódulo calcificado de 2 mm en LID, benigno. Dos nódulos pericisurales izquierdos menores de 4 mm, con aspecto de linfonodos intrapulmonares. Superficies pleurales sin alteraciones. Corazón de tamaño normal. Pericardio fino. Grandes vasos mediastínicos de trayecto y calibre normales. No se observa adenopatías mediastínicas. Escaso tejido tímico remanente de aspecto normal. Esqueleto torácico sin lesiones de aspecto agresivo.
IMPRESIÓN: Sin evidencia de diseminación torácica del primario conocido.